TC de tórax
Hallazgos: Árbol tráqueo-bronquial principal permeable. Algunos signos de impactación mucosa en lóbulo medio y língula. Pulmones sin imágenes de condensación ni nódulos sospechosos. Bandas parenquimatosas bibasales. Calcificaciones pleurales en el aspecto posterior de ambos ápices pulmonares. No identifico placas calcificadas en superficie diafragmática, derrame pleural ni engrosamientos de aspecto nodular. Pericardio sin alteraciones. Grandes vasos mediastínicos de trayecto y calibre normal. Algunas finas placas ateromatosas hipodensas, con tenues calcificaciones, en el arco y aorta descendente. Corazón de tamaño normal. Algunas calcificaciones en vasos coronarios. No se observa linfonodos mediastínicos aumentados de tamaño. No se identifica lesiones óseas traumáticas ni destructivas en esqueleto torácico. Osteopenia difusa, con algunos cambio degenerativos de la columna dorsal.
Impresión diagnóstica: Ateromatosis aortocoronaria. Calcificaciones pleurales apicales, inespecíficas.